Descripción de hallazgos: Árbol tráqueo-bronquial principal permeable. Grandes vasos mediastínicos de trayecto y calibre normal. Pulmones bien insuflados, sin imágenes de condensación ni nódulos. Se observan áreas de enfisema centrolobulillar y paraseptal distribuídas con predominio en los lóbulos superiores, discretamente mayor a derecha. No se observa derrame pleural ni neumotórax. Linfonodos mediastínicos de tamaño normal. Corazón de tamaño normal.
Impresión: Enfisema pulmonar centrolobulillar y paraseptal de predominio en lóbulos superiores, discretamente mayor a derecha.